Informe de TC de tórax

Descripción de hallazgos:
Árbol traqueo-bronquial principal permeable. Persisten las opacidades focales irregulares en el segmento ápico-posterior del LSI, posterior del LSD y apical del LII, asociadas a leve enfisema paraseptal, sin cambios. Nódulo del segmento basal lateral derecho ha aumentado levemente de tamaño, actualmente mide 7 mm (imagen 231), el nódulo del segmento apicoposterior del LSI también ha aumentado de tamaño, actualmente mide 8 mm (imagen 83). El resto de los nódulos no presentan cambios significativos. Superficies pleurales y pericardio sin alteraciones. No se observa derrame pleural. Corazón de tamaño normal. Grandes vasos mediastínicos de calibre normal. Arteria subclavia derecha aberrante, como variante anatómica. No se observan linfonodos mediastínicos aumentados de tamaño. Actualmente no se observan linfonodos cervicales aumentados de tamaño. Esqueleto torácico sin lesiones traumáticas ni infiltrativas evidentes. Quiste renal izquierdo, sin cambios.

Impresión:
Leve aumento del tamaño de los nódulos del LID y del LSI. Resolución de las adenopatías cervicales inferiores descritas previamente. Resto de los nódulos sin cambios significativos.